TOMOGRAFÍA COMPUTADA DE TÓRAX
HALLAZGOS: Árbol tráqueo-bronquial principal permeable. Pulmones bien insuflados, sin imágenes de condensación ni nódulos sospechosos. Grandes vasos mediastínicos de trayecto y calibre normal. Algunos linfonodos prevasculares y en ventana aorto pulmonar menores de 10mm. No se observa derrame pleural. Corazón de tamaño normal. Esqueleto toráxico sin lesiones destructivas.
IMPRESIÓN: Examen sin signos de diseminación torácica.